TC de tórax

Descripción de hallazgos:
Tráquea y bronquios principales permeables. No se identifica focos de condensación pulmonar. Los nódulos en el lóbulo medio (imagen 200) y en lóbulo superior derecho (imagen 85), de aspecto benigno, no presentan variaciones. Pleura y pericardio sin alteraciones. Corazón de tamaño normal. Grandes vasos mediastínicos de calibre y trayecto normales. El tronco de la arteria pulmonar mide 26 mm de diámetro. Placas de ateroma calcificadas en la raíz de la subclavia izquierda y en la aorta. No se observa adenopatías mediastínicas. No se identifican lesiones óseas traumáticas ni destructivas.

Impresión diagnóstica:
Nódulos pulmonares en lóbulos medio y superior derecho de aspecto benigno, sin cambios respecto a estudio previo.